INFORME DE TC DE TÓRAX

DESCRIPCIÓN DE HALLAZGOS:
Arbol traqueobronquial permeable. Grandes vasos mediastínicos de trayecto y calibre conservados. Enfisema centrilobulillar y paraseptal bilateral de predominio en lóbulos superiores. Nódulos pulmonares sólidos de 6 mm en segmento posterior de lóbulo superior derecho (imagen 45) y de 4 mm en segmento posterior de lóbulo inferior izquierdo (imagen 142). Opacidad en vidrio esmerilado de 14 mm en ápice pulmonar izquierdo de aspecto secuelar. Adenopatías mediastínicas calcificadas subcarinales e hiliar derecha, la mayor de 10 mm. No se observa derrame pleural. Aorta torácica con calcificaciones parietales. Corazón de tamaño normal. Pequeña banda atelectásica basal derecha.

IMPRESIÓN:
Nódulos pulmonares bilaterales de naturaleza indeterminada que se sugiere controlar en 6 meses. Enfisema pulmonar bilateral. Opacidad cicatrizal apical izquierda con linfonodos mediastínicos de aspecto secuelar.